Informe de TC de tórax

Hallazgos:
Vía aérea principal permeable. No se observa focos de condensación ni nódulos sospechosos. Bandas atelectásicas subsegmentarias bibasales. En particular, la imagen triangular descrita en la radiografía previa corresponde a atelectasias subsegmentarias del lóbulo superior izquierdo. Superficies pleurales lisas. No se observa derrame pleural. Corazón de tamaño normal. Grandes vasos del mediastino de calibre normal, permeables. Linfonodos mediastínicos de tamaño normal. Esqueleto torácico sin alteraciones significativas. Lesiones focales hepáticas, la mayor de ellas en el segmento II de 33 mm. Vesícula con cálculos calcificados de hasta 25 mm

Impresión:
Bandas atelectásicas bilaterales. Lesiones focales hepáticas, que pueden ser mejor caracterizadas con TC trifásica o RM de hígado. Colelitiasis.